Tomografía computada de tórax
Descripción de hallazgos: Árbol traqueo bronquial principal permeable. Tubo traqueal bien posicionado. Extenso foco de condensación con bronco grama aéreo del lóbulo inferior derecho. Foco de condensación de segmentos basales del lóbulo inferior izquierdo. Derrame pleural bilateral de moderada cuantía. Aorta y arteria pulmonar de calibre normal. Corazón de tamaño normal. Sonda enteral por esófago torácico con extremo distal dirigido al abdomen.
Impresión: Extenso foco de condensación compatible con foco neumónico de ambos lóbulos inferiores. Derrame pleural bilateral de moderada cuantía.